TC DE TÓRAX
ANTECEDENTES CLÍNICOS: Sospecha de fibroelastosis pleuropulmonar inicial, nódulo pulmonar del lóbulo medio. Se compara con examen de agosto de 2016.
HALLAZGOS: Vía aérea principal permeable. No se observa focos de condensación. Persiste compromiso pleuropulmonar bilateral de predominio en los lóbulos superiores, descrito en examen previo, sin variaciones significativas en su extensión. Pequeño nódulo de 4 mm en el lóbulo medio segmento lateral (imagen 159), sin cambios. No se observa nódulos sospechosos. No se observa derrame pleural. Grandes vasos del mediastino de calibre normal. Calcificación en el origen del tronco arterial braquiocefálico. Corazón de tamaño normal, sin derrame pericárdico. No se observa adenopatías mediastínicas, hiliares ni axilares. Aumento de tamaño difuso de la glándula tiroides. Esqueleto torácico sin lesiones destructivas.
IMPRESIÓN DIAGNÓSTICA: Hallazgos sugerentes de fibroelastosis pleuropulmonar, estable. Pequeño nódulo pulmonar del lóbulo medio, sin cambios.